Hallazgos:
Árbol tráqueo-bronquial principal permeable. Engrosamiento bronquial bilateral. Grandes vasos mediastínicos de trayecto y calibre normal. Arco aórtico y aorta descendente con calcificaciones parietales marginales. Pulmones moderadamente insuflados, sin imágenes de condensación. Nódulos calcificados derechos aislados, el de mayor tamaño en el lóbulo medio segmento lateral de 5mm (imagen 167). Moderado enfisema centrolobulillar, panlobulillar y paraseptal bilateral mayor en los ápices, con bula apical derecha de 34 mm. Atelectasias subsegmentarias del lóbulo medio y LSD. No se observa derrame pleural. No se observa linfonodos mediastínicos aumentados de tamaño. Linfonodos calcificados. Corazón de tamaño normal. Calcificaciones coronarias. En cortes superiores de abdomen se identifica prótesis endovascular doble lumen en aorta abdominal a nivel renal.

Impresión diagnóstica:
Signos inflamatorios bronquiales. Moderado enfisema pulmonar. Ateromatosis aórtica y coronaria.